Informe de TC de tórax
Descripción de hallazgos: Vía aérea principal permeable, de calibre conservado. Pulmones sin focos de condensación, con algunas áreas de enfisema centrolobulillar. Varios nódulos subpleurales e intracisurales de hasta 7mm (imagen 166), con aspecto de linfonodos. Pequeños nódulos sólidos de 4 mm en los segmentos basal lateral del lóbulo inferior izquierdo (imagen 162) y apical de lóbulo superior derecho (imagen 43). Bandas atelectásicas en la región anterior del lóbulo superior izquierdo. Superficies pericárdicas y pleurales sin alteraciones. Grandes vasos mediastínicos de trayecto y calibre normal. No se observa linfonodos mayores de 10 mm. Hernia hiatal con ascenso del fondo gástrico hacia el tórax, asociada a dilatación esofágica. La hernia comprime la vena cava inferior, que se encuentra permeable. Esqueleto torácico sin lesiones infiltrativas, presenta algunas zonas de espondilosis dorsal alta. Puentes óseos entre arcos costales laterales inferiores izquierdos.
Impresión diagnóstica: Gran hernia hiatal. Pequeños nódulos pulmonares bilaterales, inespecíficos.